Hallazgos:
Árbol traqueobronquial principal permeable. Leve engrosamiento de paredes bronquiales. Han aparecido nódulos centrolobulillares, algunos con distribución en árbol en brote, en el segmento posterior del lóbulo superior derecho. No se observa focos de condensación ni nódulos pulmonares sospechosos. Bandas atelectásicas bibasales, sin cambios. No se observa derrame pleural. Pericardio sin alteraciones. Grandes vasos mediastínicos de calibre y trayecto conservados. Placas calcificadas aórticas. Corazón de tamaño normal. Extensas calcificaciones en arterias coronarias. Stent en arteria coronaria descendente anterior. No se observa linfonodos mediastínicos aumentados de tamaño. Pequeños nódulos hipodensos tiroideos bilaterales. Hernia hiatal. La alteración difusa de la densidad ósea y secuelas de fracturas costales bilaterales, con componente de partes blandas asociado descrito en estudio previo, no ha variado significativamente.

Impresión diagnóstica:
Pequeño foco de bronquiolitis infecciosa en el lóbulo superior derecho. Compromiso óseo en contexto de mieloma, sin cambios. Ateromatosis aortocoronaria. Pequeños nódulos tiroideos.